TC de tórax

Descripción de hallazgos:
Tráquea y bronquios permeables, de calibre conservado. Leve engrosamiento bronquial bilateral. No se observan focos de condensación ni nódulos sospechosos. Focos de aumento atenuación en vidrio esmerilado en el segmento posterior del lóbulo superior derecho, lóbulo medio y língula, sin otros hallazgos asociados. Leve reticulado basal posterior bilateral. Derrame pleural marginal izquierdo solo visible a la altura del seno costofrénico. Grandes vasos del mediastino de trayecto y calibre normal. Placas de ateroma en la aorta, una de ellas ulcerada en el cayado. Corazón de tamaño normal. Linfonodos periesofágicos aumentados de tamaño de hasta 11 mm. Ganglio paratraqueal derecho de 12 mm. Linfonodos hiliares levemente aumentados de tamaño, menores de 10 mm. No se observan adenopatías supraclaviculares y/o axilares. No se identifican lesiones óseas destructivas.

Impresión:
Focos de vidrio esmerilado bilateral, con mayor probabilidad de origen inflamatorio. Adenopatías periesofágica y paratraqueal derecha. Aterosclerosis aórtica.